TC de tórax

Hallazgos:
Examen muy limitado por artefacto de movimiento respiratorio. Tráquea y bronquios principales permeables. Pulmones disminuidos de volumen, con opacidades reticulares subpleurales de predominio en lóbulos inferiores, engrosamiento de las paredes bronquiales asociados signos de atrapamiento aéreo hacia el lóbulo inferior izquierdo. No observo foco de consolidación pulmonar parenquimatosa. Nódulo de 4 mm lóbulo superior derecho (imagen 47). Existe derrame pleural laminar bilateral, con espesor inferior a 5 mm, drenaje multi propósito ubicado en la cavidad pleural izquierda. Corazón y vasos del mediastino de calibre y trayecto conservados, calcificación leve de la aorta y coronaria. No observo adenopatías mediastínicas. Cambios postquirúrgicos en hipocondrio izquierdo, inclusive fractura del arco lateral de la 11ª costilla.

Impresión:
Examen sin evidencia de empiema. Derrame pleural laminar (espesor menor a 5 mm) bilateral. Cambios postquirúrgicos de fractura costal en hipocondrio izquierdo. Cambios inflamatorios difusos de la vía aérea, alteración pulmonar intersticial sin caracteres de especificidad.